Tomografía computada de tórax

Hallazgos:
Se logra adecuado contraste a nivel de arteria pulmonar y ramas segmentarias. No se observan defectos de llenado sugerentes de trombos. Arteria pulmonar a nivel de la bifurcación de calibre normal. Resto de grandes vasos mediastínicos de trayecto y calibre normales. Calcificaciones parietales de aorta. Cámaras cardiacas de tamaño normal, sin desviación de septo y con relación VD/VI menor a 1. Árbol tráqueo-bronquial principal permeable. Pulmones bien insuflados, sin imágenes de condensación. Nódulo subpleural de 5 mm en el segmento apical del lóbulo superior derecho. Nódulo calcificado en el lóbulo superior izquierdo de aspecto benigno. No se observa derrame pleural. No se observa linfonodos mediastínicos aumentados de tamaño.

Impresión diagnóstica:
Examen negativo para tromboembolismo pulmonar. Ateroesclerosis aórtica. Nódulo pulmonar de naturaleza indeterminada en el lóbulo superior derecho.